Informe de TC de tórax
Descripción de hallazgos: Árbol traqueo bronquial principal permeable. No se observa focos de condensación. Persiste nódulo sólido subpleural de 6 mm en el segmento superior del lóbulo inferior izquierdo (imagen 27). Superficies pleurales sin pericardio sin alteraciones. Corazón de tamaño normal. Cambios vasos mediastínicos de trayecto y calibre normales. Presencia de tejido tímico en mediastino anterior. No se observan informados mediastínicos aumentado de tamaño. Esqueleto torácico sin lesiones traumáticas ni destructivas.
Impresión: Nódulo pulmonar izquierdo estable respecto a estudio previo.